TC de tórax

Descripción de hallazgos:
Examen técnicamente limitado por hipoinsuflación pulmonar. En estas condiciones: Árbol traqueo-bronquial principal permeable. Extensas opacidades en vidrio esmerilado de ambos lóbulo inferiores. Bronquiectasias del lóbulo superior derecho, con signos sugerentes de impactación mucosa. Lesión nodular ovalada del segmento posterior del lóbulo superior derecho. Dos nódulos calcificados de hasta 5 mm en el segmento anterior del LSD. Nódulo sólido de 4 mm en el segmento superior del LII. Corazón de tamaño aumentado, con relación VD/VI < 1.Calcificaciones coronarias y en anillos vasculares. Tronco de la arteria pulmonar de 29 mm de diámetro, permeable. Posible defecto de llene en rama de la arteria pulmonar para el segmento basal lateral derecho, en este examen no dirigido. Grandes vasos mediastínico de trayecto y calibre normales. Placa de ateroma calcificada de aorta y vasos supra aórticos Catéter venoso central yugular derecho con extremo distal en la vena cava inferior, a nivel de la confluencia de las venas hepáticas. Linfonodos paratraqueal superior derecho aumentada de tamaño, de 13 mm de diámetro menor Esqueleto torácico sin lesiones evidentes. Cambios postquirúrgicos en el aspecto anterior de la región cervical, con líquido peritiroídeo con focos de mayor densidad que podrían corresponder a contenido hemático, y alteración de densidad de la tiroides posiblemente en contexto postquirúrgico. Se identifican tubo de drenaje en relación a la región tiroidea, con trayecto adyacente a la tiroides. Bazo aumentado de tamaño, mide 145 mm de diámetro mayor Pequeña lesión hipodensa del lóbulo hepático izquierdo de 6 mm, no caracterizable en este estudio sin fase venosa. Lesiones renales bilaterales hipodensas, con bordes calcificados, no caracterizables satisfactoriamente en este estudio no dirigido.

Impresión:
Dudoso defecto de llene de rama arterial subsegmentaria del segmento basal lateral del lóbulo inferior derecho, en este estudio no dirigido, que podría corresponder a tromboembolismo pulmonar. De estimarse clínicamente necesario se puede complementar con angio TC con protocolo TEP. Extensa opacidad en vidrio esmerilado de ambos lóbulos inferiores. Podría estar en contexto de hipoinsuflación, sin poder descartar algún proceso inflamatorio o de otro origen subyacente. Bronquiectasias en el LSD una de ellas con impactacion mucosa Derrame pleural bilateral de escasa cuantía. Lesión de aspecto nodular del lóbulo superior derecho, adyacente a bronquiectasias, de naturaleza indeterminada. Nódulo pulmonar sólido del lóbulo inferior izquierdo de naturaleza indeterminada. Corazón aumentado de tamaño Ateromatosis coronaria, aortica y vasos supra aórticos. Cambios postquirúrgicos en la región cervical.